INFORME DE TC DE TÓRAX
HALLAZGOS: Traquea y bronquios principales permeables. No se observa imágenes de condensación. Opacidades retículo nodulares pulmonares bilaterales asociadas a bronquiolectasias por tracción, con compromiso de predominio basal y periférico, que impresiona de mayor cuantía que en tomografías previas. No se observa panalización. No se observa derrame pleural ni neumotórax. Grandes vasos mediastínicos de calibre normal. Corazón de tamaño normal. Calcificaciones en arterias coronarias. Linfonodos mediastínicos e hiliares de hasta 10 mm. Linfonodos periesofágicos de 4 mm. Fracturas de arcos costales posteriores izquierdos consolidadas. Acuñamiento de cuerpos vertebrales de D3, D4, D7, D8 y D12. Imagen esclerótica en cuerpo vertebral D6, sin cambios respecto a examen previo. Pequeña hernia hiatal por deslizamiento.
IMPRESIÓN DIAGNÓSTICA: Enfermedad pulmonar intersticial fibrosa con progresión del compromiso pulmonar al comparar con estudios previos.